TC de tórax

Hallazgos:
Tráquea y bronquios principales de calibre conservado y permeable. Escasas placas calcificadas en las paredes aorticas. Cateter de quimioterapia con su extremo distal en vena cava superior. Cavidades cardíacas sin alteraciones. Leve ateromatosis calcica de arterias coronarias. No se observa linfonodos mediastínicos aumentados de tamaño. Nódulo de 3 mm en el pulmon izquierdo y otro de 2 mm en el pulmón derecho, sin cambios con respecto a examen previo. No se observa condensaciones. No se observa derrame pleural ni neumotórax. Cálculo en vesícula biliar.

Impresión:
Nódulos pulmonares bilaterales sin cambios respecto a examen previo. Ateromatosis cálcica, aórtica y de arterias coronarias. Colelitiasis.